Hallazgos: Árbol traqueo-bronquial principal permeable. Pulmones sin imágenes de condensación. Masa pulmonar sólida en el segmento basal lateral del lóbulo inferior derecho que contacta la pleura, presenta densidad heterogénea y una pequeña imagen aérea en su interior. Mide 41 x 32 x 32 mm en sus ejes mayores, mientras que en el estudio previo median 37 x 32 x 32 mm. Nódulo pulmonar sólido en el segmento lateral del lóbulo medio, mide 4 mm (imagen 177), sin cambios. Superficies pleurales y pericardio sin alteraciones. Defecto diafragmático posterior bilateral con contenido adiposo. Corazón de tamaño normal. Grandes vasos mediastínicos de trayecto y calibre normales. Adenopatía hiliar derecha de 20 mm, sin cambios. No se visualizan otros linfonodos mediastínicos aumentados de tamaño. No se observa lesiones óseas infiltrativas. Secuelas de fracturas costales derechas.
Impresión diagnóstica: Masa pulmonar basal derecha, de tamaño levemente aumentado en comparación a estudio previo. Adenopatía hiliar derecha, estable en tamaño. Pequeño nódulo pulmonar del lóbulo medio, sin cambios.